TC de tórax

Hallazgos:
El examen confirma la presencia de adenopatías en el compartimento mediastínico supraaórtico y mediastino anterior conformando conglomerado, que miden hasta 27 mm, también se observa ganglios aumentados de tamaño en las regiones supraclaviculares, mayor a izquierda y cadenas yugulares inferiores a ambos lados. El corazón y las estructuras vasculares del mediastino son de calibre y trayecto normal, en especial la vena cava es permeable. No hay derrame pleural ni pericárdico. Tráquea y vía aérea central permeables, de calibre normal. Pulmones bien insuflados, sin imágenes de consolidación. En la periferia de los segmentos basales del lóbulo inferior izquierdo hay opacidades centrolobulillares agrupadas, de aspecto nodular. No se demostró lesiones óseas en tórax.

Impresión:
Voluminosas adenopatías mediastínicas, cervicales inferiores y supraclaviculares compatibles con un síndrome linfoproliferativo. Pequeñas opacidades pulmonares descritas en lóbulo inferior izquierdo, son inespecíficas, podrían ser de origen inflamatorio, se sugiere controlar.